Tomografía computada de tórax
Hallazgos: Examen técnicamente adecuado, con buena opacificación de la arteria pulmonar y sus ramas. No se observan defectos de llene en el árbol arterial pulmonar compatibles con trombos. Tronco de la arteria pulmonar de 21 mm de diámetro. Dilatación de la aurícula izquierda. Relación VD/VI < 1. Adelgazamiento del miocardio hacia el ápex, que pudiera corresponder a una secuela de infarto. Grandes vasos mediastínicos de trayecto normal. Placas calcificadas excéntricas aórticas. No se observan linfonodos mediastínicos aumentados de tamaño. Superficies pleurales y pericardio sin alteraciones. Árbol traqueo-bronquial principal permeable. Focos de relleno alveolar y vidrio esmerilado mal definidos, en segmento posterior del LSD, LM, segmento ápico posterior del LSI y segmento superior del LII. Esqueleto torácico sin lesiones traumáticas ni infiltrativas evidentes.
Impresión: Examen sin evidencias de tromboembolismo pulmonar. Focos de relleno alveolar en ambos campos pulmonares, que impresionan de origen inflamatorio-infeccioso. Cardiomegalia a expensas de crecimiento auricular izquierdo. Posible secuela de infarto hacia el ápex cardiaco. Ateromatosis aórtica.